Informe de TC de tórax

Hallazgos:
Arbol tráqueo bronquial principal permeable. No se observan focos de condensación. Atelectasias subsegmentarias en el lóbulo medio y língula. Opacidades periféricas en vidrio esmerilado en los segmentos basales posterior y lateral del lóbulo inferior derecho, con bronquiectasias por traccion asociadas, sugerente de pequeños focos de fibrosis posicional, no hay evidencias de compromiso pulmonar difuso. No se observan nódulos pulmonares mayores de 4 mm. Grandes vasos mediastínicos de trayecto y calibre normales. Algunas calcificaciones en la pared aórtica. Corazón de tamaño normal. Linfonodo paratraqueal inferior derecho que mide 11 mm. en su eje menor, con hilio adiposo conservado. No se observa derrame pleural. Foco esclerótico de 12 mm. en el cuerpo vertebral de T11, de aspecto no agresivo.

Impresión:
Pequeños focos con aspecto de fibrosis posicional en el lóbulo inferior derech, no observo evidencia de enfermedad pulmonar difusa. Eventualmente controlar. Linfonodo paratraqueal inferior derecho aumentado de tamaño, de estructura conservada.